Tomografía computada de tórax

Hallazgos:
Aorta torácica de calibre normal, permeable, sin hematomas parietales ni flap de disección. Placas ateromatosas aórticas parcialmente calcificadas. Como variante anatómica la arteria vertebral izquierda en el eje del arco aórtico. Orígenes de los troncos supraaórticos, tronco celíaco, arteria mesentérica superior y arterias renales permeables, sin áreas de estenosis. Arteria polar para el riñón derecho. Arterias bronquiales menores de 2 mm. Tronco de la arteria pulmonar mide 25 mm. Corazón de tamaño normal. Relación VD/VI menor a 1. Aumento de grosor de las paredes del VI hasta 12 mm. Fina calcificación del anillo mitral. Calcificaciones coronarias. Superficies pleurales y pericardio sin alteraciones. No se observan linfonodos mediastínicos aumentado de tamaño. Linfonodos hiliares derechos parcialmente calcificados, sin cambios. Árbol traqueo-bronquial principal permeable. En este estudio, no son visibles las opacidades en vidrio esmerilado en el LSD ni en los lóbulos inferiores. No se observa focos de condensación ni nódulos sospechosos. Pequeño nódulo de 3 mm en el segmento apical del lóbulo superior derecho. Esqueleto torácico sin lesiones destructivas. Pequeños quistes renales bilaterales, el mayor a izquierda exofítico de 11 mm.

Impresión diagnóstica:
Sin evidencias de hemorragia alveolar actual. Ateromatosis aórtica y coronaria. Leve hipertrofia ventricular izquierda.